Informe de TC de tórax
Descripción de hallazgos: Vía aérea principal permeable. Pequeño traqueocele posterolateral derecho. Leve engrosamiento de las paredes bronquiales bilateral. Ascenso del hemidiafragma derecho. No se observan focos de condensación. Bandas parenquimatosas densas en lóbulos inferiores. Nódulo de 3 mm en segmento apical del lóbulo superior derecho. Nódulo de 4 mm en la periferia del segmento anterior del lóbulo superior derecho. Tenue patrón de atenuación en mosaico bilateral, con leve menor densidad de estructuras vasculares en áreas hipodensas. Engrosamiento pleural bilateral, mayor a derecha con gruesas calcificaciones. Grandes vasos mediastínicos de calibre conservado, con placas de ateroma calcificadas parietales aórticas y en troncos supraaórticos. Corazón de tamaño normal. Linfonodos mediastínicos e hiliares de tamaño normal, algunos calcificados. Dilatación del esófago con contenido líquido y gas. Pequeña hernia hiatal por deslizamiento.
Impresión diagnóstica: Pequeños nódulos pulmonares derechos de naturaleza indeterminada. Ateromatosis cálcica aórtica y de troncos supraaórticos. Engrosamiento pleural y gruesas calcificaciones bilaterales de aspecto secuelar.